Tomografía computada de tórax
Hallazgos: Árbol traqueo-bronquial principal permeable. Finas bandas atelectásicas basales. Pulmones adecuadamente insuflados, sin imágenes de condensación ni nódulos mayores de 3 mm.. Superficies pleurales y pericardio sin alteraciones. Corazón de tamaño normal. Grandes vasos mediastínicos de trayecto y calibre normales. No se observan linfonodos mediastínicos mayores de 10 mm. Esqueleto torácico sin lesiones traumáticas evidentes.
Impresión: Examen sin hallazgos patológicos significativos.